Informe de TC de tórax

Descripción de hallazgos:
Examen técnicamente adecuado con opacificación óptima de la arteria pulmonar y sus ramas. No se observan defectos de llene compatibles con trombos, agudos o crónicos. Corazón de tamaño normal, con relación ventrículo derecho, ventrículo izquierdo menor 1, sin desviación del septo interventricular. No se observa derrame pericárdico. Grandes vasos mediastínicos de calibre normal, la aorta ascendente mide 33 mm y el tronco de la arteria pulmonar mide 23 mm. Arbol tráqueo bronquial principal permeable. No se observan imágenes de condensación, derrame pleural ni neumotórax. Pequeñas opacidades reticulares en los segmentos declives de ambos lóbulos inferiores, que pueden estar en contexto de decúbito. Linfonodos mediastínicos menores de 10 mm. Esqueleto óseo torácico sin lesiones significativas. Nefrolitiasis bilateral menor de 3 mm no obstructiva y disminución focal de áreas de parénquima renal bilateral, compatibles con cicatrices renales..

Impresión diagnóstica:
Examen sin evidencias de trombo embolismo pulmonar.